TC DE TÓRAX

DESCRIPCIÓN DE HALLAZGOS:
Traquea y bronquios principales permeables. Pulmones poco insuflados. Condensación atelectásica del lóbulo inferior izquierdo. No observo masas pulmonares. En el mediastino no se demostró adenopatías. Si bien hay numerosos ganglios especialmente la región paratraqueal inferior, estos no superan los 10 mm. Corazón de tamaño conservado. No observo alteraciones del pericardio. Derrame pleural izquierdo de leve cuantía. Aorta torácica de calibre normal, con ateroma no calcificado en el arco distal de superficie irregular. En el espacio epipericárdico izquierdo se observan dos ganglios supradiafragmáticos aumentados de tamaño hasta 15 mm. En la región supra e infraclavicular izquierda se observan ganglios numerosos pero por tamaño no superan los 10 mm.

IMPRESIÓN DIAGNÓSTICA:
Derrame pleural izquierdo. Ganglios supradiafragmáticos izquierdos aumentados de tamaño. Condensación atelectásica en lóbulo inferior izquierdo. Ateroma de la aórtica torácica.